TOMOGRAFÍA COMPUTADA DE TÓRAX
HALLAZGOS: Vía aérea central permeable. Parénquima pulmonar poco insuflado, los focos de relleno alveolar del lóbulo superior derecho y lóbulo medio han disminuido de densidad. Persiste opacidades reticulares y vidrio esmerilado concordante de distribución preferente periférica predominio lóbulos inferiores sin cambios significativos. Se han resuelto el derrame pleural izquierdo. No observo derrame pleural derecho ni pericárdico. Corazón aumentado de tamaño, caja marcapasos pared torácica superior izquierda con electrodos en la orejuela y la región apical del VD. Calcificación parcial de la aorta torácica, moderada calcificación de arterias coronarias. Sonda enteral por esófago torácico con extremo distal dirigido al abdomen. Secuelas de fracturas costales consolidadas de arcos posteriores a izquierda. Fracturas parcialmente consolidadas de arcos costales anteriores en costillas bajas a derecha. Fractura no consolidada de la apófisis trasversa derecha de C7y D1, y las cabezas de la primera a la 3ª costillas. Fracturas parcialmente consolidadas de arcos bilaterales de 2ª y 3º costillas. Fractura con inicial consolidación de acromion derecho, no desplazada. Fractura vertical del manubrio esternal. Vía venosa yugular derecha con extremo distal en vena cava superior.
IMPRESIÓN: Fracturas no desplazadas de manubrio esternal, acromion, apófisis transversas, cabezas y arcos laterales de costillas altas a derecha, en retrospectiva ya presentes en estudio previo. Disminución de la densidad de focos de neumopatía aguda en lóbulo superior derecho, lóbulo medio. No se demostró nuevos focos de neumopatía. Alteración pulmonar intersticial de patrón indeterminado, que no ha variado. Ateromatosis aortocoronaria.